TOMOGRAFÍA COMPUTADA DE TÓRAX
HALLAZGOS: Moderado artefacto de movimiento respiratorio. Árbol tráqueo-bronquial principal permeable. Grandes vasos mediastínicos de trayecto y calibre normal. Placas de ateromas calcificadas en aorta torácica, vasos supraaórticos y arterias coronarias. Pulmones bien insuflados, sin imágenes de condensación. Nódulo de 2mm en el segmento superior del lóbulo superior derecho. No se observa derrame pleural. No se observa linfonodos mediastínicos aumentados de tamaño. Corazón de tamaño aumentado, dilatación aurícula izquierda. Calcificaciones en anillo valvular aórtico y mitral.
IMPRESIÓN DIAGNÓSTICA: Pequeño nódulo pulmonar de naturaleza indeterminada. Ateromatosis cálcica de aorta, vasos supraaórticos y arterias coronarias. Calcificaciones en anillos valvular mitral y aortico.